HALLAZGOS: Tráquea y bronquios principales permeables y de calibre normal. En el lóbulo superior izquierdo se observa una pequeña área de aumento de densidad en vidrio esmerilado adyacente al mediastino. No se observan focos de condensación ni nódulos pulmonares. Opacidades de aspecto atelectásico basal bilateral. Superficies pleurales normales. En el territorio vascular pulmonar no se observan dilataciones aneurismáticas ni trombos. El grosor de la pared vascular es normal. El diámetro del tronco de la arteria pulmonar se encuentra en el límite de la normalidad (2.9 cm). Aorta y grandes vasos de configuración y calibre conservado. Leve ateromatosis aórtica. No se observa edema parietal. Llama la atención una dilatación de arterias bronquiales e intercostales bilateralmente, las cuales adoptan un trayecto tortuoso y de aspecto arrosariado. Corazón de tamaño normal. No se visualizan linfonodos hiliares o mediastínicos aumentados de tamaño.
IMPRESIÓN: Vasculitis en estudio. No se observaron signos inflamatorios ni dilataciones aneurismáticas en el territorio vascular pulmonar Dilatación de arterias bronquiales e intercostales. Pequeño foco en vidrio esmerilado en el lóbulo superior izquierdo que puede corresponder a un leve sangramiento pulmonar.